TC de tórax

Hallazgos:
Árbol tráqueo bronquial principal permeable. No se identifican focos de condensación. Nódulos pulmonares sólidos bilaterales sin cambios significativos en su número y tamaño respecto a estudio previo, el mayor a nivel del segmento ápico posterior del LSI de hasta 11 mm. No han aparecido nuevas lesiones nodulares sospechosas. Pequeñas imágenes aisladas de enfisema centrolobulillar. No se observa derrame pleural. Pericardio sin alteraciones. Corazón de tamaño normal. Ateromatosis de arterias coronarias. Grandes vasos mediastínicos de calibre y trayecto normales. Calcificaciones parietales aórticas. Artefacto de flujo de contraste en vena yugular interna izquierda. Tiroides aumentada difusamente de tamaño, identificándose al menos 4 imágenes nodulares, bilaterales, una de ellas calcificada, la mayor en el lóbulo tiroideo izquierdo, de hasta 10 mm. Engrosamiento parietal difuso del esófago, sin cambios respecto a estudio previo, presenta prótesis en su interior, la que tampoco presenta variaciones en su posición. Adenopatía mediastínica para traqueal inferior izquierda y adenopatías retrocrurales peri esofágicas de hasta 10 mm, de diámetro menor, sin cambios respecto a estudio previo. Fracturas costales bilaterales antiguas. No se observa lesiones óseas de aspecto agresivo.

Impresión:
Control de Ca gástrico diseminado según lo descrito. Bocio tiroideo con nódulos bilaterales. Ateromatosis aorto coronaria. INFORME PACIENTE PROTOCOLO SEGÚN RECIST V 1.1 LESIONES TARGET Nº Órgano Subsitio Medidas (mm) 1 Pulmon LSI (Img 60) 4 2 Pulmon LSI (Img 73) 11 3 Mediastino Periesofágico (Img 122) 10 Sumatoria Total 25 LESIONES NO TARGET Nº Órgano Subsitio 1 Pulmon Bilateral Presente Ä LESIONES NUEVAS Nº Órgano Subsitio Medidas (mm) 1 NO